TC de tórax
Hallazgos: Tráquea y bronquios principales permeables, de calibre normal. Extenso foco de condensación de predominio en el segmento apicoposterior del lóbulo superior izquierdo y en língula, asociado a áreas en vidrio esmerilado. Otros focos de condensación de menor tamaño en los segmentos basales del lóbulo inferior izquierdo. Leve derrame pleural izquierdo. Engrosamiento pleural apical bilateral. Atelectasias subsegmentarias basales bilaterales. Adenopatías aórtica y peri hiliares izquierdas de hasta 11 mm. Corazón de tamaño normal. Sin derrame pericárdico. Grandes vasos mediastínicos de trayecto y calibre normal. Esqueleto torácico sin lesiones infiltrativas ni traumáticas evidentes. Espondilosis dorsal.
Impresión: Hallazgos descritos son concordantes con neumonía multilobar en pulmón izquierdo. Derrame pleural izquierdo leve. Engrosamiento pleural apical bilateral. Adenopatías mediastínicas.